Informe de TC de tórax
Hallazgos: Examen técnicamente adecuado, con buena opacificación de la arteria pulmonar y sus ramas. No se observa defectos de llene en el árbol arterial pulmonar compatibles con trombos. Tronco de la arteria pulmonar de 19 mm de diámetro. Cámaras cardiacas de tamaño conservado, con relación VD/VI < 1. Pericardio sin alteraciones. Grandes vasos mediastínicos de calibre y trayecto habituales. Placas de ateroma calcificadas en el arco aórtico. Adenopatía subcarinal de 26 mm, previamente 21 mm y paratraqueal inferior derecha de 18 mm, previamente 11 mm. Derrame pleural derecho moderado a severo. Árbol traqueo-bronquial principal permeable. No se observa la pequeña imagen nodular en la pared anterior de la tráquea. Atelectasia casi completa del lóbulo inferior derecho y subsegmentaria del lóbulo medio. No se observa focos de condensación. Aumento de tamaño de las nódulos pulmonares bilaterales, a modo de ejemplo nódulo en el lóbulo superior derecho actualmente mide 11 mm previamente 9 mm (imagen 70), en el lóbulo superior izquierdo actualmente mide 6 mm previamente 3 mm (imagen 68), en la língula nódulo de 10 mm, previamente 7 mm (imagen 156) y en el lóbulo inferior izquierdo de 15 mm, previamente 13 mm (imagen 188). Se han hecho visibles nuevos nódulos a modo de ejemplo en la língula nódulo de 4 mm ( imagen 206), previamente no visualizado. Esqueleto torácico sin lesiones infiltrativas. Reservorio de quimioterapia en región pectoral izquierda con catéter con extremo distal en vena cava superior. Nódulo tiroideo derecho sin cambios (4 mm).
Impresión: Examen sin evidencias de tromboembolismo pulmonar. Derrame pleural derecho moderado y atelectasia pasiva del lóbulo inferior ipsilateral. Nódulos pulmonares bilaterales y adenopatías mediastínicas compatibles con implantes secundarios, de mayor tamaño y número. Resto sin cambios.